Hallazgos:
Árbol tráqueo-bronquial principal permeable. Grandes vasos mediastínicos de trayecto y calibre normal. Pulmones bien insuflados, sin sombras de condensación. Nódulo calcificado de 3 mm de diámetro en el lobulo medio, paracisural y otro de 3 mm en el segmento apicoposterior del lobulo superior izquierdo. Los otros dos nodulos subpleurales de 3 mm de diámetro del pulmón derecho no presentan variaciones. Imagen lineal de aspecto cicatricial en el lobulo superior izquierdo, No se observa derrame pleural. Se observan linfonodos paratraqueales, menores de 10 mm. sin variaciones. Corazón de tamaño normal.

Impresión diagnóstica:
Nodulos pulmonares de naturaleza indeterminada, estables en tamaño. Nodulos calcificados de aspecto benigno.